TC DE TÓRAX

HALLAZGOS:
Árbol traqueo-bronquial principal permeable. Múltiples opacidades de relleno alveolar bilateral, con condensaciones y vidrio esmerilado de predominio perihiliares en lóbulos inferiores; con cavitaciones, de predominio en ambos lóbulos superiores, asociadas a nódulos centrolobulillares y engrosamiento septal con algunas imágenes en "árbol en brote". La cavitación de mayor tamaño se encuentra en el segmento posterior de lóbulo inferior izquierdo, mide 35 mm de diámetro. Superficies pleurales y pericardio sin alteraciones. Corazón de tamaño normal. Grandes vasos mediastínicos de calibre normales. Múltiples adenopatías mediastínicas e hiliares, algunas de centro hipodenso y en conglomerados, las cuales miden hasta 13 mm en el eje menor. Esqueleto torácico sin lesiones traumáticas ni infiltrativas evidentes.

IMPRESIÓN DIAGNÓSTICA:
Los hallazgos descritos en el parénquima pulmonar impresionan corresponder a cuadro infeccioso-inflamatorio. Considerar TBC pulmonar como primera posibilidad.